TC DE TÓRAX
DESCRIPCIÓN DE HALLAZGOS: Árbol tráqueo bronquial principal permeable. En lóbulo superior derecho se observa disminución de volumen, opacidades lineales, pleuropulmonares de aspecto cicatricial y bronquiectasias de morfología irregular. También se observan bandas cicatriciales y dilatación bronquial en el segmento medial del lóbulo medio. Imágenes lineales en el segmento superior del lóbulo inferior derecho compatibles con impactación mucosa en vía aérea dilatada (broncoceles). Tenue patrón de atenuación en mosaico con zonas de menor atenuación, más destacadas lóbulo superior e inferior derecho Escasas opacidades peribronquiales en la base derecha aspecto inflamatorio. No se observan nódulos mayores de 4 mm. Superficies pleurales engrosadas en región apical derecha, en relación a opacidades cicatriciales ya descritas. Resto de pleuras y pericardio sin alteraciones. Corazón de tamaño normal. Calcificación de la válvula aórtica Grandes vasos mediastínicos de trayecto y calibre normales. Linfonodo paratraqueal derecho levemente aumentado de tamaño, mide 12 mm. Esqueleto torácico sin lesiones líticas ni infiltrativas. En cuerpo vertebral de T6 se observa imagen hiperdensa compatible con foco de enostosis.
IMPRESIÓN DIAGNÓSTICA: Imágenes cicatriciales superiores derechas y en el lóbulo medio asociado bronquiectasias pueden corresponder a secuelas de TBC. Cambios obstructivos de la vía aérea distal (bronquiolitis constrictiva).